Hallazgos:
Artefactos de movimiento respiratorio y adquisición en espiración. Árbol traqueo-bronquial principal permeable. Focos de condensación y opacidades en vidrio esmerilado parchadas de predominio peribroncovascular, periféricos en lóbulos superiores y segmentos superiores de los lóbulos inferiores. No se observan neumatocele. Bandas atelectásicas lineales bibasales. Superficies pleurales y pericardio sin alteraciones. Corazón de tamaño normal. Grandes vasos mediastínicos de trayecto y calibre normales. No se observan linfonodos mediastínicos aumentados de tamaño. Esqueleto torácico sin lesiones traumáticas ni infiltrativas evidentes.

Impresión:
Focos de condensación y opacidades en vidrio esmerilado que pueden corresponder a compromiso inflamatorio-infeccioso. Dado el contexto clínico considerar neumonía atipicica e infección por Pneumocystis Jiroveci.